TC DE TÓRAX
HALLAZGOS: Tubo traqueal bien posicionado, tráquea y bronquios principales permeables. La evaluación del parénquima pulmonar moderadamente limitada por artefacto de movimiento respiratorio. Atelectasia pasiva basal posterior de lóbulos inferiores asociada a pequeños focos de consolidación basales. Derrame pleural bilateral laminar. Corazón aumentado de tamaño en forma global, no observo trombos intracavitarios. No hay derrame pericárdico. Aorta torácica de calibre normal, con calcificación del arco y los troncos supraaórticos. Arteria pulmonar y sus ramas de calibre normal. Adenopatías mediastínicas paratraqueales inferiores y subcarinales. Calcificaciones coronarias. Esófago torácico con una sonda en su interior con extremo distal dirigido hacia el abdomen. Edema generalizado del tejido celular subcutáneo, y adiposo mediastínico.
IMPRESIÓN: Atelectasia y focos de condensación de ambos lóbulos inferiores. Mínimo derrame pleural. Edema generalizado. Adenopatías mediastínicas posiblemente reactivas. Cardiomegalia.